Informe de TC de tórax
Hallazgos: Árbol tráqueo-bronquial principal permeable. Persiste estenosis subglótica de la traquea y engrosamiento concéntrico de las paredes de ambos bronquios fuentes, bronquios lobares y algunos bronquios segmentarios, con completa obliteración del bronquio del lóbulo medio con atelectasia secundaria de este lobulo. Además se observa algunas bandas atelectasicas en el lobulo superior derecho y língula. En el lóbulo inferior izquierdo se observa algunas densidades centrolobulillares en “árbol en brote” . No se observa nódulos ni derrame pleural. Grandes vasos mediastínicos de trayecto y calibre normal. No se observa linfonodos mediastínicos aumentados de tamaño. Corazón de tamaño normal. Lipomatosis mediastinica. Fracturas costales antiguas a izquierda consolidadas.
Impresión: Lesiones estenóticas de la vía aérea sin cambios significativos con respecto a examen previo. Las opacidades centrolobulillares del lobulo inferior izquierdo pueden corresponder a bronquiolitis infecciosa.